Informe de TC de tórax
Descripción de hallazgos: Árbol traqueo-bronquial principal permeable. Divertículo traqueal posterior derecho. Pulmones sin imágenes de condensación ni nódulos sospechosos. Superficies pleurales y pericardio sin alteraciones. Corazón de tamaño normal. Grandes vasos mediastínicos de trayecto y calibre normales. El tronco de la arteria pulmonar con un calibre 29 mm. Ateromatosis coronaria. No se observa linfonodos mediastínicos aumentados de tamaño. Menor densidad del esqueleto óseo torácico, sin lesiones infiltrativas evidentes. Leve acuñamiento anterior de cuerpos vertebrales dorsales medios. Fractura con acuñamiento anterior por insuficiencia del cuerpo vertebral de L1.
Impresión: Examen sin evidencia de diseminación torácica. Ateromatosis coronaria. Acuñamiento anterior de cuerpos vertebrales dorsales medios y fractura por insuficiencia del cuerpo vertebral de L1.